Informe de TC de tórax

Hallazgos:
Examen técnicamente adecuado, con buena opacificación de la arteria pulmonar y sus ramas. Se observan defectos de llene central en el segmento distal de la arteria pulmonar izquierda y en el origen de la rama de la arteria pulmonar para el lóbulo superior derecho y en el origen de la arteria interlobar, con extensión a ramas segmentarias y subsegmentarias, compatibles con tromboembolismo pulmonar, asociado a signos de sobrecarga ventricular derecha, que se expresan por aumento de calibre de las cámaras cardiacas derechas, con relación VD/VI > 1. Dilatación del tronco de la arteria pulmonar, mide de 30 mm de diámetro. No se identifica derrame pericárdico. Árbol traqueo-bronquial principal permeable. Atelectasia parcial del lóbulo medio y atelectasias subsegmentarias bibasales. Leve derrame pleural derecho. Leve cantidad de líquido pericárdico. No se observa linfonodos mediastínicos aumentados de tamaño. Esqueleto torácico sin lesiones. Cambios degenerativos de la columna dorsal.

Impresión:
Tromboembolismo pulmonar bilateral de aspecto agudo, con signos de sobrecarga ventricular derecha. Atelectasia del lóbulo medio y atelectasias subsegmentarias bibasales. Leve derrame pleural derecho y leve derrame pericárdico. Nota: Se avisa sobre el diagnóstico a médico tratante en servicio de urgencias Dra. [NOMBRE].